TC de tórax
Hallazgos: Examen técnicamente adecuado, con opacificación apropiada de la arteria pulmonar y sus ramas. No se observa defectos de llenado en la circulación arterial pulmonar compatibles con trombos. Tronco de la arteria pulmonar de 28 mm de diámetro. Cámaras cardiacas de tamaño conservado, con relación VD/VI < 1. Aorta y vena cava superior de calibre normal. Ateromatosis aórtica y coronaria. Catéteres venosos de inserción periférica izquierdo y derecho, con extremo distal en vena cava inferior. Árbol traqueo-bronquial principal permeable. Tubo traqueal con extremo distal a 17 mm de la carina. Secreciones en el lumen de la tráquea. Han aparecido imágenes de vidrio esmerilado y condensación en las regiones apicales de los lóbulos superiores, mayor a izquierda. El resto del compromiso pulmonar similar en extensión, actualmente corresponde casi completamente a condensaciones periféricas, se acompañan de dilatación bronquial, especialmente en los segmentos basales de los lóbulos inferiores, que se encuentran disminuidos de volumen. Derrame pleural bilateral de leve cuantía. Pericardio sin alteraciones. No se observa linfonodos mediastínicos aumentados de tamaño. Esqueleto torácico sin lesiones de aspecto agresivo. Sonda enteral avanzada a abdomen.
Impresión: Examen sin evidencias de tromboembolismo pulmonar. Neumonía multifocal con patrón altamente sugerente de COVID-19, con leve mayor extensión que en estudio previo y algunos signos de organización. Derrame pleural bilateral de leve cuantía. Ateromatosis aortocoronaria.